TC de tórax
Hallazgos: Árbol traqueo-bronquial principal permeable. Persiste distorsión de la arquitectura pulmonar con elementos de fibrosis caracterizada por retículo intralobulillar subpleural de predominio basal asociado a tenues áreas en vidrio esmerilado y bronquiolectasias por tracción, engrosamiento septal y focos de relleno alveolar peribroncovasculares, de similar magnitud y distribución que en estudio previo. No se observa derrame pleural. Corazón de tamaño normal. No observo derrame pericárdico. Grandes vasos mediastínicos de trayecto y calibre normales. Placas de ateroma calcificadas aórticas. No se observan los defectos de llene descritos en los segmentos basales derechos de la arteria pulmonar, sólo persisten muy finos defectos lineales residuales. Adenopatías mediastínicas e hiliares de similar tamaño. A modo de ejemplo la adenopatía paratraqueal derecha inferior descrita persiste de 7mm de diámetro. Esqueleto torácico sin lesiones. Imagen lítica de 6 mm en el cuerpo vertebral de C6, sin cambios. Reservorio de quimioterapia en hemitórax derecho, con catéter con extremo distal en vena cava superior.
Impresión: Resolución casi completa del tromboembolismo pulmonar segmentario basal derecho. Enfermedad pulmonar difusa con elementos de fibrosis, engrosamiento septal y focos de relleno alveolar bilaterales, sin cambios significativos. Adenopatías hiliares y mediastínicas de similar tamaño. Ateromatosis aórtica.